TC de tórax
Hallazgos: Tráquea y bronquios principales permeables. Pulmones adecuadamente insuflados. No se observa focos de consolidación ni nódulos pulmonares mayores de 5 mm. En el segmento anterior del lóbulo superior izquierdo se observa un quiste simple de 6 mm, inespecífico. Opacidades reticulares y tenue vidrio esmerilado subpleurales bilaterales, sin bronquiectasias por tracción ni panalización. Atelectasias subsegmentarias en zonas declives, mayor a derecha. Superficie pleural y pericardio sin alteraciones. Corazón de tamaño normal. Grandes vasos mediastínicos de trayecto y calibre normales. No se identifica linfonodos mediastínicos ni hiliares mayores de 10 mm. Esqueleto torácico sin lesiones destructivas. Tiroides aumentada de tamaño en forma difusa. Pequeña hernia hiatal por deslizamiento.
Impresión diagnóstica: Enfermedad pulmonar difusa mínima. Bocio.